TC de tórax

Hallazgos:
Masa pulmonar, de aspecto neoplásico en el segmento basal posterior y basal lateral del lóbulo inferior derecho, que mide 68 x 70 x 82mm, de forma redondeada y bordes irregulares. Presenta realce de predominio periférico y centro necrótico. Presenta amplio contacto con la pleura parietal, la cual se observa engrosada. Opacidad en vidrio esmerilado en el lóbulo inferior derecho, rodeando la masa pulmonar, asociado a engrosamiento intersticial septal. Múltiples nódulos pulmonares bilaterales, de hasta 9mm en el lóbulo medio y hasta 10mm en el segmento lateral basal del lóbulo inferior izquierdo. Vía aérea principal permeable, con disminución de calibre de los bronquios subsegmentarios por compresión en LII. Adenopatías paratraqueales e hiliares derechas de hasta 20mm. No se observa derrame pleural ni pericárdico. Cámaras cardíacas aumentadas de tamaño. Vasos mediastínicos permeables, con placas ateromatosas cálcicas aórticas y troncos supraaórticos. Tronco de arteria pulmonar mide 27 mm. Aorta ascendente levemente dilatada hasta 39mm. Válvula protésica aórtica. Nódulo tiroideo izquierdo de 13mm. Lesiones hipodensas en los cuerpos vertebrales T11 y L1, con aspecto de hemangiomas.

Impresión diagnóstica:
Masa pulmonar derecha, de aspecto neoplásico. Múltiples nódulos pulmonares bilaterales y adenopatías mediastínicas e hiliares derechas compatibles con implantes secundarios. Opacidad en vidrio esmerilado y engrosamiento de septos en el parénquima que circunda la masa pulmonar, posiblemente linfangitis carcinomatosa. Válvula protésica aórtica con ectasia de aorta ascendente. Ateromatosis aórtica. Cardiomegalia. Nódulo tiroideo izquierdo.